Informe de TC de tórax

Hallazgos:
Árbol traqueo-bronquial principal permeable. No se observa focos de condensación ni nódulos. Opacidades reticulares subpleurales bilaterales de predominio basal asociadas a bronquiolectasias por tracción aisladas y osificaciones dendriformes. No se observa panalización ni se ha modificado la extensión del compromiso significativamente en comparación con el examen anterior. No se aprecia derrame pleural. Banda atelectásica basal derecha. Corazón de tamaño normal. Pericardio sin alteraciones. Grandes vasos mediastínicos de trayecto y calibre normales. No hay representación de las venas yugulares internas, posiblemente por secuelas de trombosis. Leve dilatación de arterias bronquiales e intercostales. No se observa linfonodos mediastínicos aumentados de tamaño. Esqueleto torácico sin lesiones traumáticas ni destructivas. Reservorio de quimioterapia pectoral derecho con extremo distal del catéter en vena cava superior.

Impresión:
Estudio sin evidencia de diseminación torácica de primario conocido. Enfermedad pulmonar difusa con mínima fibrosis, con patrón indeterminado para UIP, sin cambios significativos.